Tomografía computada de tórax
Descripción de hallazgos: Tráquea y bronquios principales permeables y de calibre normal. En el parénquima persisten los nódulos pulmonares compatibles con metástasis. No han aparecido nuevos nódulos. Los nódulos vistos en el examen anterior no presentan variaciones significativas de su tamaño. Superficies pleurales normales. Grandes vasos de corazón de configuración y tamaño normal. En el mediastino persiste una adenopatía adyacente al arco aórtico, sin variaciones, mide 2.1 cm.
Impresión: Nódulos pulmonares y adenopatía mediastínica sin variaciones al comparar con estudio anterior.